Hallazgos: Árbol tráqueo-bronquial principal permeable. Grandes vasos mediastínicos de trayecto y calibre normal. Pulmones bien insuflados, sin imágenes de condensación. Opacidad nodular peribronquial en el segmento basal posterior del LID de aspecto inespecífico. Opacidad lineales de aspecto residual en lóbulo superior izquierdo y segmento lingular. No se observa derrame pleural. No se observa linfonodos mediastínicos aumentados de tamaño. Corazón de tamaño normal.
Impresión diagnóstica: Examen sin evidencias de compromiso infeccioso pulmonar. Pequeño opacidad nodular peribronquial basal derecha inespecífica.